TC DE TÓRAX
HALLAZGOS: Árbol tráqueo-bronquial principal permeable. Vasos mediastínicos de calibre y trayecto conservados, con placas de ateroma parietales aórticas. Pulmones adecuadamente insuflados. Persisten los focos de condensación en los segmentos basales de los lóbulos inferiores y el compromiso atelectásico, sin variaciones significativas respecto a TC del 26 de noviembre de 2012. Bandas atelectásica en el lóbulo medio. Persisten nódulos menores a 4 mm, sin variación. No se identifica derrame pleural ni neumotorax. Corazón de tamaño normal, con calcificaciones en el anillo mitral. Alambres de cerclaje de esternotomía continuos. Fracturas de cuerpos vertebrales dorsales.
IMPRESIÓN: Condensaciones bibasales persistentes asociadas a compromiso atelectásico sin variaciones con respecto a estudio previo. La persistencia de estas alteraciones supone algún grado de organización. Ateromatosis calcica aortica.